Tomografía computada de tórax
Hallazgos: Tráquea y bronquios principales de configuración habitual. Extensas áreas de vidrio esmerilado de distribución periférica y peribroncovascular, bilateral, asociadas en parte de ellas a bronquioloectasias (lo que sugiere fibrosis en dichas áreas). En otras zonas estas densidades son más confluentes con aspecto de ocupación del espacio alveolar y en otras adopta un patrón perilobulillar. Se observa evidente aumento de las opacidades con respecto a examen previo de enero de este año Se identifica algunas opacidades nodulares centrolobulillares y escasos lobulillos de mayor transparencia. No se identifican imágenes de derrame pleural ni neumotórax. Aorta torácica de diámetro normal. La arteria pulmonar aumentada de calibre mide hasta 39 mm. Adenopatías paraaórticas de hasta 11 mm en su eje corto y pretraqueales de hasta 19 mm en su eje corto. En el espacio mediastínico prevascular se identifica una imagen ovalada con densidad de partes blandas de 28 mm de diámetro transverso, que posiblemente corresponde a adenopatía. Corazón de tamaño normal sin signos de derrame pericárdico.
Impresión: Enfermedad pulmonar intersticial, con patrón no clásico de UIP. Si bien existe la posibilidad de UIP con patrón radiológico atípico, la distribución peribroncovascular y la presencia de patrón perilobulillar en algunas lesiones hacen plantear la posibilidad de focos de neumonia organizada. Las densidades centrolobulillares y los lobulillos de mayor transparencia son elementos que hacen plantear también la posibilidad de neumonitis por hipersensibilidad. Signos de hipertensión pulmonar.